INFORME DE TC DE TÓRAX
DESCRIPCIÓN DE HALLAZGOS: Vía aérea central permeable. No se identifican focos de condensación ni nódulos sospechosos. Superficie pleural de aspecto normal, sin derrame. Corazón de tamaño normal, sin derrame pericárdico. Grandes vasos mediastínicos de trayecto y calibre normales. No se observan adenopatías mediastínicas. No se identifican lesiones óseas traumáticas ni destructivas en el esqueleto torácico.
IMPRESIÓN DIAGNÓSTICA: Examen sin evidencias de diseminación torácica de su patología conocida.